HALLAZGOS:
Derrame pleural derecho persiste de similar cuantía, alcanzando un espesor de 5 cm hacia el receso costofrénico posterior, donde se encuentra ubicado un catéter de drenaje percutáneo tipo Pigtail, el derrame presenta realce lineal difuso de las hojas pleurales y áreas de loculación hacia antero - medial, con una extensa adherencia del lóbulo medio. La traquea y ambos bronquios principales se encuentran permeables, pero existe oclusión por material espumoso del bronquio para el lóbulo medio, con neumonia post obstructiva. También se observa atelectasia del lóbulo inferior derecho, con impactación mucosa de sus bronquios segmentarios. El campo pulmonar izquierdo se observa bien expandido, sin focos de consolidación, salvo una pequeña atelectasia periférica basal posterior. Ganglios mediastínicos prominentes paratraqueales y adenopatías subcarinales. Corazón de tamaño normal. Aorta torácica elongada, tortuosa, con calcificaciones. Calcificaciones coronarias. Las imágenes del abdomen superior muestra atrofia renal derecha y un nódulo en el aspecto más anterior de bazo. También muestra hígado de bordes romos y bazo aumentado de tamaño, sugerente de daño hepático.

IMPRESIÓN DIAGNÓSTICA:
Derrame pleural derecho organizado, que no ha variado significativamente en su cuantía respecto a control previo. Tapones mucosos ocupando el bronquio lobar para el lóbulo medio y los bronquios segmentares basales del lóbulo inferior derecha, atelectasia del lóbulo inferior derecho y condensación del lóbulo medio. Adenopatías mediastínicas de aspecto reactivas. Ateroma aórtico - coronario. Signos de daño hepático. Atrofia renal derecha, nódulo esplenico.